HALLAZGOS: Examen técnicamente adecuado, con buena opacificación de la arteria pulmonar y sus ramas. No se identifican defectos de llene en el árbol arterial pulmonar que sean compatibles con trombos. El tronco de la arteria pulmonar mide 24 mm. Corazón de tamaño normal, sin signos de sobrecarga de cavidades derechas. No se observa derrame pericárdico. Restantes grandes vasos mediastínicos de trayecto y calibre habitual. No se observan linfonodos mediastínicos aumentados de tamaño. Linfonodos axilares de morfología conservada, pero con prominencia en su tamaño bilateral, alcanzando hasta los 11 mm. Árbol traqueobronquial principal permeable. No se observan focos de condensación ni nódulos pulmonares sospechosos. No se observa derrame pleural. Estructura ósea sin lesiones de aspecto agresivo.
IMPRESIÓN: Examen sin evidencias de tromboembolismo pulmonar. Linfonodos prominentes axilares bilaterales, inespecíficos.